TOMOGRAFÍA COMPUTADA DE TÓRAX

DESCRIPCIÓN DE HALLAZGOS:
Árbol traqueo-bronquial principal permeable. Nódulo sólido de 4 mm en segmento anterior del lóbulo superior derecho (imagen 82), Pequeñas opacidades nodulares sub sólidas de entre 3 y 5 mm en el segmento posterior del lóbulo superior derecho (imagen 123), 2 adyacentes a la cisura menor (imagen 119), en segmento anterior del lóbulo superior izquierdo (imagen 52) y en segmento basal posterior del lóbulo inferior izquierdo (imagen 179), presentes en estudio previo y que impresionan de similar tamaño. No identifico imágenes de condensación. Tenues opacidades en vidrio esmerilado subpleural en el aspecto posterior de ambas bases pulmonares, que persisten con la adquisición en prono y no ha variado significativamente. Bandas atelectásicas bibasales. Superficie pleural y pericardio sin alteraciones. Grandes vasos mediastínicos de trayecto y calibre normal. Placas ateromatosas hipodensas parcialmente calcificadas aórticas, identificando una placa ulcerada en aorta torácica descendente supradiafragmática aproximadamente a nivel de T12, que no ha variado significativamente. Troncos supraaórticos de origen habitual, con placas calcificadas en su origen. Corazón de tamaño normal. Calcificaciones en vasos coronarios. No observo linfonodos mediastínicos ni axilares aumentados de tamaño. Esqueleto torácico sin lesiones de aspecto infiltrativo ni destructivo evidentes. Calcificaciones gruesas en la mama derecha. Glándula tiroides aumentada de tamaño, con nódulos hipodensos de hasta 16 mm a derecha y algunas calcificaciones. Cambios postquirúrgicos de gastrectomía.

IMPRESIÓN:
Pequeños nódulos pulmonares bilaterales indeterminados, estables. Tenues opacidades en vidrio esmerilado bibasales, que no han variado significativamente. Correlacionar con antecedentes de quimioterapia si corresponde. Ateromatosis aortocoronaria y de vasos supraaórticos, con placa ulcerada en aorta descendente supradiafragmática. Bocio multinodular.